TOMOGRAFÍA COMPUTADA DE TÓRAX
HALLAZGOS: Los nódulos pulmonares pequeños descritos en estudios previos no presentan cambios de morfología ni tamaño. No han aparecido otros nódulos. No se observan focos de condensación. En las regiones posteriores se observan algunas opacidades lineales y de aspecto atelectásico subsegmentario. No se visualizan focos de condensación. Grandes vasos de trayecto y calibre conservado. Corazón de tamaño normal. Pericardio sin alteraciones. Vía venosa con extremo en vena cava superior. Linfonodos hiliares y mediastínicos normales. Ganglio calcificado hiliar derecho. No se observan adenopatías cervicales o axilares.
IMPRESIÓN: Control linfoma no Hodgkin. Pequeño nódulo pulmonar sin cambios al comparar con estudios previos. No se observa aumento de tamaño de linfonodos mediastínicos hiliares o parietales.